Informe de TC de tórax
Hallazgos: Vía aérea principal permeable. Ha disminuido significativamente el compromiso pulmonar, se han resuelto los nódulos centrolobulillares en “árbol en brote” y los nódulos cavitados, persistiendo algunos pequeños focos de relleno alveolar peribroncovasculares periféricos en los lóbulos superiores y segmento superior del lóbulo inferior derecho. Superficies pleurales y pericardio sin alteraciones. Grandes vasos mediastínicos de calibre conservado. Corazón de tamaño normal. No se observan linfonodos mediastínicas aumentadas de tamaño. Esqueleto torácico sin lesiones destructivas.
Impresión: Significativa disminución del compromiso pulmonar bilateral, en contexto de TBC, según antecedentes.